TC de tórax

Hallazgos:
Árbol traqueo-bronquial principal permeable. No se observa imágenes de condensación. Pequeñas calcificaciones puntiformes periféricas en el segmento basal anterior del lóbulo inferior derecho, inespecíficas, sin cambios. Nódulo pulmonar de 2 mm en el segmento apicoposterior del lóbulo superior izquierdo (imagen 64), sin variación de tamaño. No se observa nuevos nódulos pulmonares. Imagen ovalada paracisural izquierda (Imagen 189) con características de linfonodo, visto en estudios previos. Superficies pleurales y pericardio sin alteraciones. Corazón de tamaño normal. Grandes vasos mediastínicos de trayecto y calibre normales. Ateromatosis cálcica del arco aórtico y arterias coronarias. No se observa linfonodos mediastínicos aumentados de tamaño. Esqueleto torácico sin lesiones traumáticas ni infiltrativas evidentes.

Impresión diagnóstica:
Pequeño nódulo pulmonar lóbulo superior izquierdo de carácter indeterminado, sin cambios. Ateromatosis cálcica aortocoronaria.